TC DE TÓRAX
DESCRIPCIÓN DE HALLAZGOS: Control fin de tratamiento, cáncer de recto etapa III operado, quimioterapia adyuvante. Se cuenta con examen de febrero de 2018. Hallazgos. Vía aérea principal permeable, de paredes engrosadas. Secreciones en el bronquio lobar superior izquierdo. No se observa focos de condensación ni nódulos pulmonares de carácter sospechoso. Pequeño nódulo con calcificación central apical derecho, benigno, que no ha cambiado. Grandes vasos mediastínicos permeables y de calibre conservado. Corazón de tamaño normal. No se observa derrame pericárdico. Aumento difuso de tamaño de la glándula tiroides. Reservorio de quimioterapia pectoral derecho, con extremo de catéter en vena cava superior. No se observa derrame pleural ni adenopatías. Sin lesiones óseas de carácter agresivo. Secuela de fractura de la apófisis espinosa de T1 y de arcos costales anteriores derechos.
IMPRESIÓN: Sin evidencia de diseminación secundaria. Bocio difuso.